Informe de TC de tórax
Descripción de hallazgos: Tráquea y bronquios principales permeables. Progresión de la extensión de las opacidades centradas en la via aérea predominantes en los lóbulos superiores, con aumento de las bronquiectasias y bronquiolectasias por tracción mayor a izquierda. Se ha hecho evidente tambien un compromiso subpleural. El extenso compromiso fibrosante del LII no presenta cambios significativos. No se observa patrón en panal de abejas. Disminución de las opacidades centrolobulillares en vidrio esmerilado, mayor hacia superior y derecha. Persiste el patrón mosaico predominante en lóbulo medio. No se observa derrame pleural ni pericárdico. Corazón de tamaño conservado. Grandes vasos mediastínicos de calibre conservado. Ateromatosis calcificada del arco aórtico. No se observan linfonodos en FID, hiliares ni axilares. Aumento de tamaño. No se observan lesiones óseas traumáticas ni infiltrativas.
Impresión: Enfermedad pulmonar fibrosante. El compromiso del LII pudiera corresponder a cambios post actínicos. El compromiso subpleural y broncocéntrico que compromete los otros lóbulos y que ha aumentado, puede corresponder a Neumonia organizada post radioterapia. Un diagnostico diferencial del compromiso de los lobulos superiores es la fibroelastosis pleuropulmonar con componente centrado en la vía aérea.